TOMOGRAFÍA COMPUTADA DE TÓRAX
HALLAZGOS: Árbol tráqueo-bronquial principal permeable. Tubo de traqueostomía bien posicionado. Vía venosa subclavia derecha con extremo distal en vena cava superior. Sonda enteral avanzada hacia el abdomen. Aorta ascendente de 30 mm de diámetro, aorta descendente de 21 mm de diámetro, tronco de la arteria pulmonar de 22 mm de diámetro. Todos los valores anteriores en rango normal. Imágenes de condensación y atelectasia en segmentos posteriores de ambos lóbulos inferiores, menor que en examen previo. No se han agregado otras opacidades pulmonares. Superficies pleurales sin alteraciones. Linfonodos mediastínicos de tamaño normal. Corazón de tamaño normal. Espondilosis dorsal.
IMPRESIÓN: Imágenes de condensación y atelectasia en segmentos posteriores de ambos lóbulos inferiores, de menor tamaño que en examen previo.